DESCRIPCIÓN DE HALLAZGOS:
Neumotorax derecho de moderada cuantia. Mediastino en linea media. Numerosos micronodulos en los lóbulos superiores, con tendencia a confluir en los sectores posteriores conformando sendas lesiones densas de contorno irregular, de 2,8 cm a derecha y 2 cm a izquierda, compatibles con Silicosis. Extenso enfisema centrolobulillar y paraseptal, de predominio en lóbulos superiores, sin cambios. Foco de condensación lingular superior, presenta menor tamaño en comparación a examen previo, en este control mide 16 mm. de diámetro mayor. Árbol tráqueo-bronquial principal permeable. Grandes vasos mediastínicos de trayecto y calibre normal, con algunas calcificaciones parietales en arco aórtico Linfonodos mediastínicos menores de 10 mm. de diámetro menor. Corazón de tamaño normal, con algunas calcificaciones en arterias coronarias. Adenopatías hiliares bilaterales sin cambios.

IMPRESIÓN:
Disminución de tamaño del foco de condensación lingular, en comparación a examen previo. Extenso enfisema pulmonar. Neumotorax derecho de moderada cuantia. Patron micronodular en los lóbulos superiores compatible con Silicosis.